INFORME DE TC DE TÓRAX

DESCRIPCIÓN DE HALLAZGOS:
Tráquea y bronquios principales permeables y de calibre normal. Leve dilatación bronquial en ambos lóbulos superiores. En el parénquima se observan múltiples áreas de relleno alveolar de distribución parcheada, asociado a opacidades nodulares centro lobulillares, muchas de ellas con morfología de árbol en brote. Algunas de estas áreas de ocupación presentan imágenes aéreas en su espesor algunas de cuales corresponden a bronquios dilatados y otras pequeñas cavidades. Las alteraciones descritas predominan en los lóbulos superiores. No se observa derrame pleural. Grandes vasos de configuración y calibre normal. Ateromatosis aórtica. Corazón aumentado de tamaño. Linfonodos prominentes, todos ellos menores de 10 mm en el mediastino.

IMPRESIÓN:
Las alteraciones descritas en el parénquima pulmonar son compatibles con un compromiso infeccioso con diseminación broncógena, en cuyo diagnóstico diferencial debe incluirse una tuberculosis.